TC de tórax

Descripción de hallazgos:
Arbol tráqueo bronquial principal permeable. No observo bronquiectasias. Han disminuido de tamaño las adenopatías mediastínicas, persisten linfonodos subcarinales y en hilio pulmonar derecho de hasta 7 mm. Ha disminuido significativamente el marcado engrosamiento insterticial peribroncovascular, mediastinico y septal. En el parénquima pulmonar persiste foco de condensación que compromete periferia y segmentos basales del lóbulo inferior derecho, ya no se observa condensación del LII. No observo fibrosis pulmonar. No hay lesiones cavitadas. Derrame pleural bilateral de leve cuantía. Aorta torácica y arteria pulmonar de calibre normal. Corazón de tamaño normal. No hay derrame pericárdico. No observo lesiones óseas. Los cortes que incluyen el abdomen muestran un aumento de tamaño del hígado, y ausencia del bazo. Adenopatías axilares bilaterales.

Impresión:
Significativa regresión de adenopatías hiliares, mediastínicas y compromiso intersticial pulmonar. Disminución de los focos de condensacion pulmonar, persiste foco periférico de segmentos basales de lóbulo inferior derecho. Persiste derrame pleural bilateral, de leve cuantía. Adenopatías axilares bilaterales. Importante hepatomegalia.